Hallazgos:
Vía aérea principal permeable. No se observa focos de condensación ni nódulos pulmonares de carácter sospechoso. Tampoco derrame pleural. Discreto engrosamiento septal liso pulmonar bilateral. Grandes vasos mediastínicos permeables y de calibre conservado. Calcificaciones parietales en aorta. Corazón de tamaño normal, no se observa derrame pericárdico. No se identifican adenopatías según criterio de tamaño. Ascenso de la cúpula frénica derecha. Signos de mastectomía derecha. Sin lesiones óseas de carácter agresivo.

Impresión:
Algunos signos de edema pulmonar. Ateromatosis aórtica.